Hallazgos:
Vía aérea principal permeable. Algunos de los nódulos pulmonares han aumentado de tamaño, a modo de ejemplo, un nódulo endobronquial del segmento medial del lóbulo medio mide 10 mm y medía 7 mm (imagen 75), otro nódulo del segmento basal posterior del lóbulo inferior derecho ha aumentado de 10 a 11 mm y dos nódulos paracisurales izquierdos ha aumentado de 4 a 7 mm. Los restantes nódulos pulmonares descritos en estudio anterior no presentan cambios significativos. Persisten bandas atelectásicas de aspecto cicatricial, descritas en exámenes anteriores. No se observa focos de condensación. No presenta derrame pleural. Leve aumento de tamaño de la aurícula izquierda. Pericardio sin alteraciones. Grandes vasos mediastínicos e hiliares de trayecto y calibre normal. Imagen central hipodensa en rama arterial pulmonar del segmento basal lateral del lóbulo inferior izquierdo, que impresiona corresponder a artefacto por flujo. Adenopatías mediastínicas descritas en examen previo han aumentado de tamaño: la subaórtica medía 15 mm y ahora mide 25 mm, paratraqueal inferior derecha medía 21 mm y ahora mide 24 mm , paratraqueal izquierda medía 15 mm y ahora mide 27 mm, subcarinal medía 15 mm y ahora mide 27 mm. Esqueleto torácico sin evidencia de lesiones infiltrativas. Secuelas de fracturas costales izquierdas.

Impresión diagnóstica:
Nódulos pulmonares bilaterales, algunos de mayor tamaño respecto a estudio anterior. Aumento de tamaño de adenopatías mediastínicas.